TC DE TÓRAX
DESCRIPCIÓN DE HALLAZGOS: Examen técnicamente adecuado, con buena opacificación de la arteria pulmonar y sus ramas. No se observan defectos de llene endovasculares en el árbol arterial pulmonar compatibles con trombos. Tronco de la arteria pulmonar de 31 mm de diámetro. Relación VD/VI mayor a 1. Grandes vasos mediastínicos sin alteraciones. Adenopatias mediastínicas e hiliares de hasta 13 mm en su eje menor. Corazón aumentado de tamaño, con crecimiento ventricular derecho con reflujo del medio de contraste hacia las vena cava inferior. Superficies pleurales y pericardio sin alteraciones. Árbol traqueo-bronquial principal permeable. Áreas de aumento de la densidad en vidrio esmerilado, quistes pulmonares, panalización y bronquiectasias por tracción.
IMPRESIÓN: Examen sin evidencias de tromboembolismo pulmonar. Enfermedad pulmonar difusa con elementos de fibrosis compatible con UIP. Signos de hipertensión pulmonar. Signos de insuficiencia cardiaca derecha. Adenopatías mediastínicas e hiliares, probablemente en el contexto de enfermedad pulmonar de base.